TC de tórax

Antecedentes clínicos:
Lesión indeterminada superior derecha.

Hallazgos:
El aumento de densidad superior derecho en la radiografía impresiona estar dado por calcificación levemente hipertrófica del cartílago en la primera costilla derecha con sobreproyección de estructuras de la pared torácica. No se observan nódulos, masas o focos de condensación en este estudio. Superficies pleurales normales. Corazón y grandes vasos aspecto radiológico normal. Linfonodos mediastínicos e hiliares sin alteraciones.

Impresión diagnóstica:
Examen sin hallazgos sospechosos de una lesión intrapulmonar.